Tomografía computada de tórax

Hallazgos:
En el lóbulo superior derecho se observa una condensación que contacta la cisura, asociado a un área de aumento de densidad en vidrio esmerilado que lo rodea. En el resto del parénquima no se observan nódulos ni condensación. No hay derrame pleural. En el mediastino los grandes vasos presentan configuración y calibre normal. No se observan linfonodos hiliares o mediastínicos aumentados de tamaño.

Impresión:
Condensación en el lóbulo superior derecho. Se sugiere controlar hasta resolución completa.